INFORME DE TC DE TÓRAX

HALLAZGOS:
Árbol traqueo- bronquial principal permeable. Pulmones sin imágenes de condensación. Nódulo de 3 mm en segmento anterior del lóbulo superior derecho (imagen 42). Nódulos en el lóbulo medio de 4 y 5 mm (imagen 148 y 164). Nódulos de 3 y 4 mm en segmento basal posterior y basal lateral del lóbulo inferior izquierdo (imagen 198 y 220). Nódulos en vidrio esmerilado de 3 mm en segmento posterior del lóbulo superior derecho y apicoposterior del lóbulo superior izquierdo (imagen 65 y 79 respectivamente); otro de 3 mm en segmento basal posterior del lóbulo inferior derecho (imagen 152). Superficies pleurales y pericardio sin alteraciones. Corazón de tamaño normal. Grandes vasos mediastínicos de trayecto y calibre normales. Ateromatosis cálcica en la raíz aórtica y arco aórtico. No se observa linfonodos mediastínicos, hiliares ni axilares aumentados de tamaño. Linfonodos cervicales inferiores izquierdos de hasta 6 mm. Esqueleto torácico sin lesiones traumáticas ni destructivas. Hernia hiatal. Hernias diafragmáticas posteriores con contenido adiposo. Esteatosis hepática difusa.

IMPRESIÓN:
Nódulos pulmonares bilaterales, de naturaleza indeterminada. Ateromatosis cálcica de la aorta leve. Hernia hiatal. Esteatosis hepática difusa.